Tomografía computada de tórax

Hallazgos:
Tráquea y bronquios permeables y de calibre normal. Pequeño traqueocele de 5 mm. Engrosamiento bronquial bilateral secundario al tabaquismo. Nódulo de 3 mm en el segmento apical del lóbulo superior derecho. Nódulo de 5 mm en el segmento basal lateral del lóbulo inferior izquierdo. Enfisema centrolobulillar y paraseptal visible en los lóbulos superiores. Grandes vasos y configuración y calibre conservado. Corazón de tamaño normal. Linfonodos mediastínicos sin alteración.

Impresión:
Enfisema pulmonar. Nódulos pulmonares de naturaleza indeterminada.